TOMOGRAFÍA COMPUTADA DE TÓRAX

HALLAZGOS:
Arbol tráqueo bronquial principal permeable. Pequeño tráqueocele póstero lateral derecho. No se observan imágenes de condensación ni nódulos mayores de 4 mm. Superficie pleural y pericardio sin alteraciones. Corazón de tamaño normal. Grandes vasos mediastínicos y supraaórticos de calibre y trayecto normales. No se observa linfonodos mediastínicos aumentados de tamaño. Esqueleto torácico sin lesiones de aspecto agresivo. Secuela traumática en la unión costocondral del tercer arco costal derecho.

IMPRESIÓN DIAGNÓSTICA:
Examen sin hallazgos significativos.